TC de tórax
Hallazgos: Vía aérea principal permeable. Ascenso del hemidiafragma izquierdo. No se observa focos de condensación. Mínimo enfisema pulmonar centrolobulillar. No se observa derrame pleural. Superficie pleural lisa. Grandes vasos mediastínicos permeables. Placas de ateroma parcialmente calcificadas aórticas. Pequeñas colaterales venosas en el mediastino medio, ¿secuelas de trombosis venosa crónica?. No se observa adenopatías mediastínicas. La adenopatía hiliar izquierda ha aumentado significativamente de tamaño, mide 20 x 20 mm y previamente medía 13 x 17 mm, además han aparecido otras adenopatías en el hilio izquierdo de centro hipodenso de 12 mm en el eje menor. Estas adenopatías disminuyen el calibre de la rama de la arteria pulmonar y del bronquio para el segmento anterior del lóbulo superior izquierdo. Asociado a ellas han aparecido pequeños nódulos satélite peribroncovasculares en el lóbulo superior izquierdo, de hasta 4 mm. Corazón de tamaño normal, no se observa derrame pericárdico. Reservorio de quimioterapia en región pectoral derecha, con extremo distal de catéter en vena cava superior. Esqueleto torácico sin lesiones destructivas. Nódulo con densidad de tejido adiposo en los músculos escapulares derechos, de 25 mm, posiblemente lipoma, sin cambios. Pequeña hernia hiatal por deslizamiento.
Impresión: Significativo aumento de tamaño y número de las adenopatías hiliares izquierdas. Aparición de pequeños nódulos pulmonares en el lóbulo superior izquierdo, que puede ser de origen inflamatorio o neoplásico. Ateromatosis aórtica. Pequeña hernia hiatal.